TOMOGRAFÍA COMPUTADA DE TÓRAX

DESCRIPCIÓN DE HALLAZGOS:
Árbol tráqueo-bronquial principal permeable. Grandes vasos mediastínicos de trayecto y calibre normal. Pulmones regularmente insuflados, sin imágenes de condensación. Enfisema paraseptal y centrolobulillar con predominio en ápices pulmonares y basal izquierdo. Nódulo de 3 mm. en segmento apical del LSD. Nódulo de 4 mm. en segmento lingular inferior del LSI. Nódulo de 3 mm. en segmento basal posterior del LII. Bula 24 mm. en el segmento apicoposterior del LSI. Bandas atelectásicas bibasales. No se observa derrame pleural. No se observa linfonodos mediastínicos aumentados de tamaño. Corazón de tamaño normal.

IMPRESIÓN:
Enfisema pulmonar. Nódulos pulmonares bilaterales, de naturaleza indeterminada.